Informe de TC de tórax
Descripción de hallazgos: Árbol traqueobronquial principal permeable. Nódulo pulmonar calcificado en lóbulo superior izquierdo (imagen 17). Pequeño nódulo de 2 mm en segmento apicoposterior del lóbulo superior izquierdo, inespecífico. No se observan imágenes de condensación. Atelectasia subsegmentaria basal anterior izquierda y en lóbulo medio. Leve derrame pleural izquierdo, con densidad de líquido, sin signos de tabicación. No hay evidente engrosamiento pleural en este estudio sin contraste. Corazón de tamaño normal. Calcificaciones en la válvula aórtica. Leve derrame pericárdico. Grandes vasos mediastínicos de trayecto y calibre normales. Ateromatosis cálcica de la raíz aórtica, arco aórtico y arterias coronarias. No se observan calcificaciones en la aorta ascendente. No se observa linfonodos mediastínicos aumentado de tamaño. Esqueleto torácico sin lesiones traumáticas ni infiltrativas.
Impresión: Nódulo pulmonar calcificado izquierdo, de aspecto benigno. Leve derrame pleural izquierdo y leve derrame pericárdico. Valvulopatía aórtica. Ateromatosis cálcica aorto coronaria.